TOMOGRAFÍA COMPUTADA DE TÓRAX

HALLAZGOS:
Examen técnicamente adecuado, con buena opacificación de la arteria pulmonar y sus ramas. Defectos de llene en la bifurcación de rama arterial pulmonar lingular, compatible con trombos. Defecto de llene en la bifurcación de la rama arterial para los segmentos singulares, compatible con trombo. Tronco de la arteria pulmonar de 23 mm de diámetro. Cámaras cardiacas de tamaño conservado, con relación VD/VI < 1. Cardiomegalia. Grandes vasos mediastínicos sin alteraciones. Aorta con calcificaciones parietales. No se observan linfonodos mediastínicos aumentados de tamaño. Superficies pleurales y pericardio sin alteraciones. Árbol traqueo-bronquial principal permeable. Atelectasias subsegmentarias bibasales. Sonda enteral avanzada hacia abdomen. Esqueleto torácico sin lesiones.

IMPRESIÓN DIAGNÓSTICA:
Tromboembolismo pulmonar segmentario izquierdo de aspecto agudo, sin signos de sobrecarga ventricular. Atelectasias subsegmentarias bibasales. Cardiomegalia